Informe de TC de tórax

Descripción de hallazgos:
Árbol traqueo bronquial principal permeable. Han desaparecido la lesión cavitada del lóbulo superior izquierdo y las imágenes de árbol en brote, persistiendo algunas de estas últimas en el lóbulo superior izquierdo y en el lóbulo medio, no presentes en estudio previo. Persisten algunas imágenes densas nodulares con retracción y algunas calcificaciones en ambas regiones apicales y en el segmento superior del lóbulo inferior derecho. Pequeñas zonas de enfisema centrolobulillar en el segmento posterior del lóbulo inferior derecho. No hay derrame pleural ni neumotórax. Corazón de tamaño normal, sin derrame pericárdico. Grandes vasos del mediastino de calibre normal. No se observa linfonodos mediastínicos mayores de 10 mm.

Impresión diagnóstica:
Lesiones compatibles con secuelas de TBC en ambos lóbulos superiores, las que han disminuido con respecto a estudios previos. Sin embargo, la presencia de densidades puede estar en contexto de cuadro activo en evolución.